TC de tórax

Descripción de hallazgos:
Bocio multinodular, con nódulo hiperdenso de 3.6 cm en lóbulo izquierdo que desplaza y comprime traquea superior, sin cambios con examen previo. Árbol traqueo-bronquial principal permeable. Pulmones adecuadamente insuflados, sin imágenes de condensación ni nódulos. Mínimo enfisema centrolobulillar. Bandas atelectásicas bibasales, sin cambios. Superficies pleurales sin alteraciones. Corazón de tamaño normal. Pericardio sin alteraciones. Calcificaciones parietales aórticas y coronaria. Grandes vasos mediastínicos de trayecto normales. Tronco de arteria pulmonar mide 32 mm. No se observan linfonodos mediastínicos mayores a 10 mm. Esqueleto torácico sin lesiones. Se observan varias imágenes nodulares paravertebrales en relación a neuroforámenes de T7 a T12, con densidad similar al canal medular que pueden corresponder como primera posibilidad a quistes radiculares.

Impresión diagnóstica:
Bocio multinodular con disminución de traquea superior sin cambios con examen previo. Dilatación del tronco de arteria pulmonar. Ateromatosis calcica aortica y coronaria. Bandas atelectásicas basales sin cambios. Imágenes descritas a nivel paravertebral deben ser estudiadas en forma dirigida.